Tomografía computada de tórax

Hallazgos:
Vía aérea central principal permeable. Leve dilatación bronquial cilíndrica en lóbulo medio y lóbulos inferiores. No se observa focos de condensación ni nódulos sospechosos. Tenues opacidades reticulares basales posteriores que persisten en prono, inespecíficas y que no han variado significativamente. Superficies pleurales y pericardio sin alteraciones. Corazón de tamaño normal. Grandes vasos mediastínicos permeables. Aorta torácica de calibre en límite normal, mide 38mm de diámetro máximo en aorta ascendente. Leve dilatación de la raíz aórtica, mide máximo 42 mm en la región sinusal. Placas ateromatosas mixtas en arco, aorta descendente y en vasos supraaórticos. La adenopatía paratraqueal inferior izquierda persiste de similar tamaño respecto a estudio previo, mide 9 mm No han aparecido otras adenopatías. Esqueleto torácico sin lesiones infiltrativas. Reservorio de quimioterapia en región pectoral derecha con extremo distal en vena cava superior.

Impresión diagnóstica:
Adenopatía paratraqueal inferior izquierda estable. Leve dilatación de la raíz aórtica, ateromatosis aórtica y de troncos supraaórticos. Resto del estudio sin cambios.